Hallazgos: Árbol traqueo bronquial permeable No se observan imágenes de condensación. Lesión de aspecto residual en ápice izquierdo con focos de calcificación. Nódulos calcificados bilaterales en ambas regiones apicales y en la língula compatibles con granulomas residuales. No se observan nódulos sospechosos. Bandas atelectásicas subsegmentarias bibasales Pericardio sin alteraciones. En superficie pleural izquierda se observa engrosamiento focal calcificado de aspecto de placa en arco posterior 8 costilla, sin otras alteraciones. Corazón de tamaño normal. Arterias coronarias calcificadas. Aorta de calibre y trayecto normal, calcificada en su trayecto ascendente, arco aórtico, descendente y ramas supra-aórticas. Vena cava superior e inferior de trayecto y calibre normales. No se observan linfonodos mediastínicos aumentados de tamaño. Esqueleto torácico con cambios degenerativos, sin lesiones traumáticas ni infiltrativas evidentes. Aumento de volumen de la tiroides. Lesiones quísticas renales derechas
Impresión diagnóstica: Granulomas calcificados benignos que se corresponden con las imágenes nodulares visibles en radiografía. Placa pleural izquierda. Ateromatosis aórtica y de arterias coronarias Bocio leve.